Tomografía computada de tórax
Hallazgos: Arbol traqueobronquial principal permeable. Derrame pleural izquierdo moderado, con signos de engrosamiento pleural. Atelectasia parcial del LII y gruesa banda atelectásica en el LSI. Leve derrame pleural derecho. Opacidades en vidrio esmerilado parcheadas, mayores derecha de predominio perihiliar, con engrosamientos septales bilaterales mayores a derecha. Granuloma calcificado en el LSD y LID. Tronco de la arteria pulmonar dilatado (31 mm). Resto de grandes vasos mediastínicos de calibre normal. Corazón aumentado de tamaño. Gruesas calcificaciones en la válvula aórtica. Adenopatías mediastínicas paratraqueales superiores e inferiores, paraaórticas, y subcarinales bilaterales de hasta 26 mm. Nódulos calcificados pleurales derechos hacia las bases. Aorta toráxica y arterias coronarias con placas calcificadas. No se observen lesiones óseas torácicas traumáticas o destructivas. Suturas metálicas esternales. Colelitiasis.
Impresión: Derrame pleural izquierdo moderado, con engrosamiento pleural leve. Atelectasia y condensación en el LII. Derrame pleural derecho leve. Signos de edema pulmonar. Cardiomegalia. Aumento de calibre de la arteria pulmonar sugerente de hipertensión. Adenopatías mediastínicas.